Hallazgos: Árbol traqueo-bronquial principal permeable. Pulmones adecuadamente insuflados, sin imágenes de condensación ni nódulos sospechosos. Finas densidades lineales de aspecto residual en el segmento lingular inferior y basal anteromedial del LII. Grandes vasos mediastínicos de trayecto y calibre normales. No se observa linfonodos mediastínicos aumentado de tamaño. Corazón de tamaño normal. Pericardio fino. Superficie pleural lisa.
Impresión: Sin evidencia de diseminación intratorácica de su enfermedad de base